Tomografía computada de tórax

Hallazgos:
El parénquima pulmonar persisten los múltiples nódulos compatibles con metástasis, con aparición de algunos nódulos que no eran visibles en estudio previo. La mayoría de los nódulos visualizados en examen anterior han aumentado de tamaño. Por ejemplo, uno ubicado en la língula que media 6,5 mm actualmente mide 9. Una lesión que se ubica en el segmento ápico posterior del lóbulo superior izquierdo que media 7, actualmente 8 mm. Un nódulo de segmento superior del lóbulo inferior izquierdo que media 5 mm actualmente mide 9,4 y a derecha un nódulo de segmento basal posterior que media 3 mm actualmente mide 5. No se observan focos de condensación ni derrame pleural. Grandes vasos de configuración y calibre conservado. Ateromatosis aórtica. Corazón de tamaño normal. No se observa linfonodos hiliares o mediastínicos aumentados de tamaño. No se identifica lesiones óseas.

Impresión diagnóstica:
Control de nódulos pulmonares, con aparición de algunos de ellos que no eran visible en estudio previo y aumento de tamaño de nódulos medidos en estudio anterior.